Tomografía computada de tórax

Descripción de hallazgos:
Examen técnicamente adecuado, con buena opacificación de la arteria pulmonar y sus ramas. Multiples defectos de llene central, y algunos periféricos, que comprometen ramas segmentarias y subsegmentarias de la arteria pulmonar para los lóbulos superior e inferior derecho, segmento anterior del lóbulo superior izquierdo y segmentos basales izquierdos. Tronco de la arteria pulmonar de 26 mm de diámetro. Cámaras cardiacas de tamaño conservado, con relación VD/VI < 1. Grandes vasos mediastínicos sin alteraciones. No se observan linfonodos mediastínicos aumentados de tamaño. Superficies pleurales y pericardio sin alteraciones. Árbol traqueo-bronquial principal permeable. Pulmones adecuadamente insuflados, sin imágenes de condensación ni nódulos sospechosos. Esqueleto torácico sin lesiones traumáticas ni infiltrativas evidentes.

Impresión:
Tromboembolismo pulmonar agudo segmentario y subsegmentario según lo descrito, sin signos de sobrecarga ventricular.